Descripción de hallazgos:
Vía aérea principal permeable. No se observa focos de condensación ni nódulos pulmonares sospechosos. Nódulo sólido de 4mm en segmento anterior del lóbulo superior izquierdo (imagen 107, serie1), sin cambios. No se observa derrame pleural. Grandes vasos mediastínicos permeables y de calibre conservado. Corazón de tamaño normal. Calcificaciones coronarias. Linfonodos mediastínicos de tamaño normal. Esqueleto torácico sin lesiones destructivas.

Impresión:
Examen sin cambios al comparar con estudio anterior.